Descripción de hallazgos:
Árbol traqueo-bronquial permeable. Enfisema paraseptal en ambos lóbulos superiores, de predominio derecho, sin cambios. Nódulo sólido de 9 mm en língula (Imagen 98), de mayor tamaño que en estudio previo, antes medía 5 mm. Nódulo sólido en el segmento basal posterior del LII (Imagen 130) de mayor tamaño respecto a examen previo, mide 7 mm, antes medía 6 mm. Nódulo sólido de 7 mm en el segmento basal posterior del lóbulo inferior derecho (Imagen 133) de mayor tamaño que en estudio previo, antes medía 6 mm Los nódulos descritos en el segmento apical del LSD (Imagen 49) y el basal lateral del LII (Imagen 87), ademas de nodulos cavitados centrales del LII no presentan cambios. Superficies pleurales y pericardio sin alteraciones. Corazón de tamaño normal. Grandes vasos mediastínicos calibre normal. Reservorio de quimioterapia en tejido subcutáneo de pared torácica superior izquierda, con catéter con su extremo distal en vena cava superior, la que presenta un corto tramo de oclusión inmediatamente distal al catéter, con abundante circulación colateral especialmente al sistema acigos y a la vena cava superior izquierda persistente. Linfonodos subcarinales, estas menores a 10 mm. Nódulo tiroideo en lóbulo derecho sin cambios.

Impresión diagnóstica:
Múltiples nódulos pulmonares bilaterales, algunos de ellos de mayor tamaño respecto a examen previo. Oclusión antigua de la vena cava superior derecha.